DESCRIPCIÓN DE HALLAZGOS: Traquea y bronquios principales permeables. Vasos mediastínicos de calibre conservado Áreas de tenue aumento de la atenuación en vidrio esmerilado parcheadas bilaterales, asociada a engrosamiento de septos interlobulillares y areas de atrapamiento aéreo. Patrón reticular y áreas en vidrio esmerilado subpleurales y de predominio en lóbulos inferiores asociados a bronquiolectasias por tracción en estas mismas zonas. No hay cambios significativos respecto a control previo. No se observan focos de condensación. Aorta con calcificaciones parietales. Crecimiento biauricular. No se observa derrame pericárdico. Persisten linfonodos paratraqueales derechos levemente aumentados de tamaño. No se observa derrame pleural. Cambios degenerativos de columna dorsal.
IMPRESIÓN: Enfermedad pulmonar difusa con fibrosis, sin cambios significativos respecto a examen anterior. Ateromatosis aórtica. Crecimiento biauricular.